Informe de TC de tórax

Hallazgos:
Tráquea permeable. Algunas secreciones en el lumen de la tráquea y bronquio fuente izquierdo, que se extienden a los bronquios segmentarios del lóbulo inferior izquierdo, obstruyendo casi la totalidad de sus lúmenes. Ascenso del hemidiafragma izquierdo. Condensación y atelectasia parcial del lóbulo inferior izquierdo. Opacidades en vidrio esmerilado peribroncovasculares en el lóbulo inferior derecho, no evidentes en estudio anterior. Enfisema pulmonar bilateral paraseptal y centrolobulillar. Opacidad nodular alargada en el lóbulo superior derecho de 7 mm y otras pequeñas imágenes nodulares estables desde el 2010. Derrame pleural laminar izquierdo. No se observa neumotórax. Grandes vasos mediastínicos de calibre y trayecto habituales. Corazón de tamaño normal. Calcificaciones en arterias coronarias. Linfonodos mediastínicos de tamaño normal. Neumoperitoneo. Asas intestinales aumentadas de calibre en rango patológico.

Impresión diagnóstica:
Condensación y atelectasia parcial del lóbulo inferior izquierdo, con signos de obstrucción bronquial por secreciones. Derrame pleural laminar izquierdo. Opacidad en vidrio esmerilado en el lóbulo inferior derecho, inespecífica. Ateromatosis cálcica de arterias coronarias. Dilatación de asas intestinales y neumoperitoneo. Enfisema pulmonar.